Hallazgos: Arbol traqueo bronquial principal permeable. Grandes vasos mediastínicos de trayecto y calibre conservado. Pulmones bien insuflados, sin imágenes de condensación. En el segmento basal posterior del lóbulo inferior derecho se observan áreas de engrosamiento intralobulillar adyacentes a osteofitos de columna vertebral torácica. Nódulo subpleural de 4 mm en el segmento superior del lóbulo inferior derecho. No se observa derrame pleural. Se observan algunos linfonodos pretraqueales, subcarinales y prevasculares todos menores a 10 mm. Corazón de tamaño normal. Aorta y arterias coronarias con calcificaciones parietales.
Impresión diagnóstica: Nódulo pulmonar basal derecho de naturaleza indeterminada. Ateromatosis aórtica y de arterias coronarias. Escasos elementos de fibrosis pulmonar adyacente a gruesos osteofitos de vertebras dorsales.